Descripción de hallazgos:
Árbol traqueo-bronquial principal permeable. No se identifica imágenes de condensación ni nódulos. Pequeña opacidad subpleural de aspecto atelectásico en el segmento basal anterior del lóbulo inferior derecha. Superficies pleurales y pericardio sin alteraciones. Corazón de tamaño normal. Grandes vasos aórticos su grandes vasos mediastínicos de calibre y trayecto conservados. No se identifica linfonodos aumento de tamaño. Esqueleto torácico sin lesiones óseas infiltrativas evidentes. Secuelas de fracturas costales posteriores derechas.

Impresión diagnóstica:
Examen sin hallazgos significado patológico.